TOMOGRAFÍA COMPUTADA DE TÓRAX
HALLAZGOS: Árbol traqueo-bronquial principal permeable. Pulmones adecuadamente insuflados, sin focos de condensación. No se observan nódulos pulmonares sospechosos. Superficies pleurales y pericardio sin alteraciones. Corazón de tamaño normal. Grandes vasos mediastínicos de trayecto y calibre normales. No se observan linfonodos mediastínicos aumentados de tamaño. Esqueleto torácico sin lesiones. Foco de enostosis en el manubrio esternal. Hernia hiatal por deslizamiento.
IMPRESIÓN: Examen sin signos de diseminación metastásica. Hernia hiatal.